DESCRIPCIÓN DE HALLAZGOS: Árbol traqueo-bronquial principal permeable. Cambios cicatriciales en el lóbulo superior izquierdo sin variaciones significativas. El nódulo en vidrio esmerilado apical derecho mide 4 mm (imagen 43) y el nódulo sólido del lóbulo superior izquierdo mide 4 mm (imagen 71), estables desde 2017. No han aparecido otros nódulos. No se identifican focos de condensación. Superficies pleurales y pericardio sin alteraciones. Corazón de tamaño normal. Grandes vasos mediastínicos de trayecto y calibre normales. No se observa linfonodos mediastínicos aumentados de tamaño. Esqueleto torácico sin lesiones de aspecto agresivo. Bocio multinodular, sin cambios significativos.
IMPRESIÓN DIAGNÓSTICA: Examen sin evidencias de diseminación torácica.